Informe de TC de tórax
Hallazgos: Artefacto de movimiento que limita parcialmente la evaluación. Árbol traqueo-bronquial principal permeable. No se observa imágenes de condensación. Múltiples pequeños nódulos pulmonares bilaterales de distribución aleatoria, con cavitación de algunos de éstos, que miden hasta 6 mm y que en general no han variado significativamente su tamaño. Superficies pleurales y pericardio sin alteraciones. Corazón de tamaño normal. Grandes vasos mediastínicos de trayecto y calibre conservado. Placas cálcicas tronco braquiocefálico derecho y carótida común izquierda. No se identifica linfonodos mediastínicos ni axilares aumentados de tamaño. Esqueleto torácico sin lesiones traumáticas ni infiltrativas evidentes. Reservorio de quimioterapia en región pectoral derecha, con extremo distal del catéter en vena cava superior.
Impresión diagnóstica: Nódulos pulmonares bilaterales compatibles con implantes secundarios, que en su mayoría impresionan estables. Leve ateromatosis de vasos supraaórticos.